Informe de TC de tórax

Descripción de hallazgos:
Vía aérea principal permeable. No se observa focos de condensación. Imagen quística pulmonar de 12 mm en el segmento basal lateral del lóbulo inferior derecho, inespecífica. No se observa nódulos pulmonares mayores de 4 mm. Opacidad en banda subpleural en el lóbulo medio, de aspecto residual. Dos pequeños nódulos calcificados periféricos en el lóbulo superior izquierdo, benignos. No se observa derrame pleural. Superficies pleurales lisas. Grandes vasos mediastínicos permeables y de calibre normal. Corazón de tamaño normal. No se observa derrame pericárdico. Linfonodos mediastínicos de tamaño normal, algunos calcificados a nivel paratraqueal inferior izquierdo. No se visualiza el lóbulo tiroideo izquierdo. Esqueleto torácico sin lesiones destructivas.

Impresión diagnóstica:
Sin evidencias de diseminación secundaria.